Tomografía computada de tórax

Descripción de hallazgos:
Vía aérea principal permeable. No se observa focos de condensación. Pequeños nódulos sólidos los segmentos medial del LM (imagen 175), basal posterior y basal anteromedial del LII (imágenes 179 y 174) de 4 mm y 3 mm respectivamente, sin cambios. No han aparecido otros nódulos. Superficies pleurales y pericardio sin alteraciones. Corazón de tamaño normal. Grandes vasos mediastínicos de trayecto y calibre normal. El tronco de la arteria pulmonar mide 24 mm de diámetro. No se observa adenopatías mediastínicas. Reservorio de quimioterapia en el plano subcutáneo de la región pectoral derecha con extremo distal del catéter en aurícula derecha.

Impresión:
Pequeños nódulos pulmonares bilaterales de naturaleza indeterminada, estables.